TOMOGRAFÍA COMPUTADA DE TÓRAX
HALLAZGOS: Árbol tráqueo-bronquial principal permeable. Grandes vasos mediastínicos de trayecto y calibre normal. Pulmones bien insuflados, sin imágenes de condensación ni nódulos. Atelectasias bibasales subsegmetarias. No se observa derrame pleural. No se observa linfonodos mediastínicos aumentados de tamaño. Corazón de tamaño normal. Nódulos tiroideos, el de mayor tamano de 14 mm Lesiones osteolíticas multiples en columna dorsal y fractura de T5 por aplastamiento. Fractura de la 5 y 7 costilla izquierda con signos de consolidación en evolución.
IMPRESIÓN DIAGNÓSTICA: Lesiones óseas de aspecto de implante secundario en columna dorsal. Fracturas costales izquierdas. Nódulos tiroideos.